TC de tórax
Hallazgos: Traquea y bronquios principales permeables. Condensación y opacidad en vidrio esmerilado en el lóbulo inferior derecho. No se observan nódulos. Atelectasia del segmento basal posterior izquierdo. Moderado derrame pleural bilateral. Corazón de tamaño normal. Pericardio sin alteraciones. Grandes vasos mediastínicos de trayecto y calibre normales. El tronco de la arteria pulmonar mide 26 mm. Placas de ateroma calcificadas en aorta. No se observan linfonodos mediastínicos aumentados de tamaño. Esqueleto torácico sin lesiones destructivas.
Impresión: Condensación en el lóbulo inferior derecho. Atelectasia bibasal. Moderado derrame pleural bilateral. Ateroesclerosis aórtica.